INFORME DE TC DE TÓRAX
HALLAZGOS: Árbol traqueo-bronquial principal permeable. Pulmones adecuadamente insuflados, no se observan focos de condensación. Nódulo del segmento superior del lóbulo inferior derecho actualmente mide 17 mm (imagen 145), en el segmento lateral del LM mide 5 mm (imagen 163) y otro de 3 mm (imagen 146), y el del segmento inferior de la língula de 10 mm (imagen 200), sin cambios. Engrosamiento nodular peribronquial de 21 mm en segmento basal posterior del lóbulo inferior derecho (imagen 189), que ha crecido al comparar con estudios previo. No se han encontrado nuevos nódulos. Superficies pleurales y pericárdicas sin alteraciones. No se observa derrame pleural. Corazón de tamaño normal. Grandes vasos mediastínicos de calibre y trayecto normales. Ateromatosis coronaria. Como variante anatómica se observa arco aórtico bovino. Linfonodos hiliares derechos de hasta 10 mm sin cambios. Linfonodos paracardiacos derechos sin cambios respecto a examen previo. Esqueleto torácico sin lesiones traumáticas ni infiltrativas evidentes.
IMPRESIÓN DIAGNÓSTICA: Nódulos pulmonares bilaterales, los del lóbulo inferior derecho de mayor tamaño que en estudio previo. Adenopatías hiliares y paracardiacas sin cambios. Ateromatosis coronaria.